Informe de TC de tórax

Hallazgos:
Tráquea y bronquios principales permeables, moderado engrosamiento difuso, liso, de la pared traqueal y de bronquios principales, que respeta la pared posterior de la tráquea, calcificación lineal de algunis cartílagos traqueales. En los segmentos anteriores de los lóbulos superiores, y segmentos basales de los lóbulos inferiores existe bronquios levemente dilatados. La aorta torácica es de calibre normal, el tronco de la arteria pulmonar tiene un diámetro transverso de 2.8 cm. El corazón es de tamaño normal. No observo alteraciones pericárdicas. El esófago torácico es de características tomográficas habituales. Hay numerosos linfonodos paratraqueales, de diámetro inferior a los 10 mm. No hay adenopatías axilares, hiliares ni supraclaviculares. El lóbulo derecho del hígado exhibe una gruesa calcificación hacia posterior.

Impresión:
Engrosamiento parietal de tráquea y bronquios principales, de características sugerentes de policondritis recidivante. Leves bronquiectasias.